TC de tórax

Hallazgos:
Adecuado contraste de la arteria pulmonar y sus ramas. No se observa defectos de llene sugerentes de trombos. Tronco arterial pulmonar de calibre normal, mide 22 mm. Corazón de tamaño normal, no se observa derrame pericárdico. Aorta torácica permeable de calibre normal, con algunas placas de ateroma calcificadas parietales. Moderado derrame pleural izquierdo. Condensación - atelectasia que compromete la totalidad del lóbulo superior izquierdo, con menor calibre de las estructuras vasculares de este lóbulo e interrupción brusca de la columna aérea en el bronquio lobar. Adenopatías cervicales inferiores bilaterales, prevasculares, paratraqueales superiores derechas e inferiores bilaterales, subcarinales e hiliares de hasta 16 mm. Extensa panalización en el pulmón derecho, con predominio basal y periférico, estos cambios también son visibles en las porciones valorables del pulmón izquierdo. Algunas opacidades en vidrio esmerilado peribroncovasculares en el pulmón derecho. No se observa nódulos pulmonares. Fractura con signos de consolidación en evolución del sexto arco costal anterior derecho, el hueso este nivel presenta osteólisis.

Impresión:
Sin evidencia de tromboembolismo pulmonar. Condensación - atelectasia lobar superior izquierda, de aspecto neoplásico. Moderado derrame pleural izquierdo. Adenopatías cervicales inferiores, hiliares y mediastínicas bilaterales. Enfermedad pulmonar difusa fibrosante con patrón de UIP. Ateromatosis aórtica. Fractura del sexto arco costal anterior derecho, posiblemente en hueso patológico.